Descripción de hallazgos: Vía aérea principal permeable. Patrón micronodular de distribución perilinfática difuso, bilateral y simétrico, con mayor compromiso medio y superior, algunos de estos micronódulos confluyendo en nódulos de hasta 10 mm (imagen 77). Pequeños focos de condensación subpleurales que comprometen principalmente los tercios medios de ambos pulmones, asociados a leve retracción pleuroparenquimatosa adyacente. Irregularidad de la superficie pleural bilateral. No se aprecia derrame pleural. Corazón de tamaño normal. Ateromatosis cálcica de vasos coronarios. No se observa derrame pericárdico. Grandes vasos mediastínicos permeables, de calibre normal. El tronco de la arteria pulmonar mide 26 mm. Ateromatosis aórtica y de vasos supraaórticos. Adenopatías axilares, paratraqueales superiores e inferiores derechas, hiliares e interlobares bilaterales de hasta 12 mm. No se observan lesiones óseas destructivas. Secuelas de fracturas costales anteriores bilaterales.
Impresión: Patrón nodular perilinfático asociado a adenopatías axilares, mediastínicas e hiliares bilaterales y focos de condensación, que plantean el diagnóstico diferencial de sarcoidosis. Ateromatosis aortocoronaria y de vasos supraaórticos.